TC de tórax
Hallazgos: Árbol traqueo-bronquial principal permeable. No se observan focos de condensación. Enfisema paraseptal en lóbulo superior derecho. La opacidad peribroncovascular de 6 mm en el segmento basal anteromedial del lóbulo inferior derecho (imagen 215) y nódulo sólido en el segmento superior del lóbulo inferior derecho (imagen 199) sin variaciones significativas respecto a estudio previo. No se observan nuevos nódulos sospechosos. Atelectasia redonda basal posterior izquierda sin cambios, asociado a engrosamiento pleural. Corazón tamaño normal. Superficie pericárdica sin alteraciones. Cambios postquirúrgicos de reemplazo valvular aórtico y de aorta ascendente. Grandes vasos mediastínicos permeables. Flap de disección aórtico con extensión a los vasos supraaórticos y aorta infra abdominal conocido, sin variaciones significativas en su extensión. No se observan adenopatías mediastínicas. Cambio degenerativos dorsales. No se observan lesiones óseas destructivas en el esqueleto torácico. Reservorio de quimioterapia pectoral derecho con extremo distal de catéter en vena cava superior Alambres de esternotomía continuos.
Impresión diagnóstica: Control de nódulos pulmonares sin cambios. No han aparecido nuevos nódulos. Enfisema paraseptal. Resto del estudio sin variaciones significativas.